Informe de TC de tórax
Hallazgos: Extensas placas pleurales calcificadas bilaterales, incluyendo la pleura diafragmática. Pequeños focos de condensacion parcialmente confluentes en ambos lobulos inferiores Focos de condensación y atelectasia cicatricial en ambos lóbulos superiores. Aorta y arteria pulmonares de trayecto y calibre normales. Aumento de tamaño biauricular. No se observa derrame pleural ni pericárdico. Densidades lineales e irregulares de aspecto intersticial en las bases, de dificil evaluacion por artefactos de movimiento.
Impresión: Hallazgos compatibles con neumonia multifocal. Lesiones cicatriciales en ambos lobulos superiores. Extensas placas pleurales y signos de compromiso intersticial en las bases, posiblemente por exposicion a asbesto. Crecimiento biauricular.